TC de tórax

Descripción de hallazgos:
Examen técnicamente limitado por poca insuflación pulmonar y artefacto de movimiento. Extenso neumomediastino y enfisema de las partes blandas que se extiende a toda la pared torácica y extremidades superiores. Hidroneumotórax izquierdo de leve cuantía, con contenido líquido de baja densidad. Tubo de drenaje pleural ingresa por la pared anterolateral izquierda del tórax, y su extremo se encuentra adyacente a la aorta ascendente y al tronco de la arteria pulmonar. Árbol tráqueo-bronquial principal permeable. Importante disminución del volumen del lóbulo superior derecho con presencia de algunos bronquios difusamente dilatados con aspecto de bronquiectasias. Engrosamiento de paredes bronquiales, hallazgo más evidente en lóbulos inferiores, que sugieren enfermedad de la vía aérea. Disminución del volumen del lóbulo superior derecho. Atelectasia subsegmentaria lingular. Nódulo sólido de 9 mm en el segmento apicoposterior del lóbulo superior izquierdo. Nódulo semisólido de 7 mm en el segmento lingular del lóbulo superior izquierdo. Nódulo de 3 mm en el segmento superior del lóbulo inferior derecho. Grandes vasos mediastínicos de trayecto y calibre normal. Ateromatosis cálcica de la aorta, vasos supraaórticos y arterias coronarias. Algunos linonodos mediastínicos calcificados. Corazón de tamaño normal.

Impresión diagnóstica:
Extenso neumomediastino y enfisema de las partes blandas de la pared torácica que alcanza extremidades superiores. Hidroneumotórax izquierdo de leve cuantía. Tubo de drenaje pleural izquierdo adyacente a la aorta ascendente y tronco de la arteria pulmonar. Signos de enfermedad de la vía aérea, con presencia de bronquiectasias en el lóbulo superior derecho. Disminución del volumen del lóbulo superior derecho. Nódulo sólido del lóbulo superior izquierdo indeterminado. Nódulo semisólido del lóbulo superior izquierdo y pequeño nódulo del lóbulo inferior derecho, de naturaleza indeterminada. Adenopatías mediastínicas calcificadas. Ateromatosis cálcica aortocoronaria y de vasos supraaórticos. Examen técnicamente limitado.